DESCRIPCIÓN DE HALLAZGOS: Examen técnicamente adecuado, con buena opacificación de la arteria pulmonar y sus ramas. No se observan defectos de llene en el árbol arterial pulmonar compatibles con trombos. Tronco de la arteria pulmonar de 30 mm de diámetro. Cámaras cardiacas de tamaño conservado, con relación VD/VI < 1. Grandes vasos mediastínicos sin alteraciones. Árbol traqueo-bronquial principal permeable. Han aparecido múltiples focos de relleno alveolar y vidrio esmerilado centrolobulillares y peribroncovasculares, multilobares, de predominio en ambos lóbulos superiores y segmentos basales de ambos lóbulos inferiores. Atelectasias subsegmentarias de ambos lóbulos inferiores. Ha aparecido derrame pleural bilateral, leve, de mayor cuantía a derecha. Adenopatía hiliar derecha de 10 mm. Esqueleto torácico sin lesiones traumáticas ni infiltrativas evidentes. Catéter venoso yugular derecho, con extremo distal en vena cava superior.
IMPRESIÓN: Examen negativo para tromboembolismo pulmonar. Múltiples focos de relleno alveolar y vidrio esmerilado, de reciente aparición, de aspecto inespecífico, de posible origen inflamatorio - Infeccioso Derrame pleural bilateral. Resto sin cambios.